TC de tórax

Hallazgos:
Barra antecedentes clínicos: Hemoptisis Hallazgos. Traquea y bronquios principales permeables, de calibre conservado, sin defectos endoluminales ni salientes de perfil. Campos pulmonares adecuadamente insuflados. No se observan focos de condensación pulmonar ni imágenes nodulares sospechosas. Pequeñas imágenes de aspecto quístico de ubicación centrilobulillar y paraseptal de distribución difusa compatibles con enfisema. Engrosamiento de las paredes de los bronquios segmentarios de predominio perihiliar bilateral. Engrosamiento pleural apical derecho asociado a la presencia de pequeñas imagenes nodulares calcificadas de aspecto secuelar cicatricial. No hay áreas engrosamiento intersticial ni derrame pleural. Cavidad cardíaca de tamaño conservado. No se observa derrame pericárdico. Aorta torácica de calibre y trayecto normal, sin defectos endoluminales. El tronco de la arteria pulmonar es de calibre y trayecto normal en sus ramas observan permeables. No se observan adenopatías hiliares ni mediastínicas mayores de 10 mm.

Impresión diagnóstica:
Enfisema centrilobulillar y paraseptal difuso. Engrosamiento de las paredes de los bronquios segmentarios de aspecto inflamatorio - Infeccioso. Cambios de aspecto secuelar apicales derecho.